Descripción de hallazgos: Árbol tráqueo-bronquial principal permeable. Pulmones bien insuflados, sin sombras de condensación ni nódulos. No se observa derrame pleural. No se observa linfonodos mediastínicos aumentados de tamaño. Corazón de tamaño normal. Grandes vasos mediastínicos de trayecto y calibre normal. Destrucción del séptimo cuerpo vertebral dorsal por densidad de partes blandas, que se extiende hacia izquierda comprometiendo los elementos posteriores y partes blandas paravertebrales, ingresando al canal raquídeo y contactando saco tecal y ocupando el neuroforamen ipsilateral. Pequeño hemangioma en el cuerpo de la quinta vértebra dorsal.
Impresión diagnóstica: Lesión lítica de la séptima vértebra dorsal con los caracteres descritos. No se identifican otros signos de diseminación intratorácica.